Hallazgos: Vía aérea principal permeable. Enfisema paraseptal en lóbulos superiores. Pequeñas opacidades alveolares periféricas en el segmento superior del lóbulo inferior izquierdo. Múltiples nódulos pulmonares bilaterales, de distintos tamaños, de bordes espiculados, varios de ellos cavitados, el mayor de aproximadamente 19 mm, ubicado en el segmento posterior del lóbulo superior derecho. No se observa derrame pleural. Grandes vasos mediastínicos de calibre normal, con algunas placas de ateroma calcificadas en aorta. Corazón de tamaño normal. Linfonodos mediastínicos de tamaño normal, algunos calcificados. Aumento de tamaño de la glándula tiroides, con algunas imágenes hipodensas y una porción que se extiende al mediastino. Pequeña hernia hiatal y diafragmáticas posteriores bilaterales con contenido adiposo. Imagen focal hepática hipodensa de 23 mm, que pudiera corresponder a quiste. Lesión focal sólida en la cola del páncreas de aspecto neoplásico. Pequeño nódulo suprarrenal izquierdo de 8 mm. Imagen esclerótica en el cuerpo vertebral T11 de 6 mm, inespecífica.
Impresión: Nódulos pulmonares bilaterales compatibles con implantes secundarios. Ateromatosis cálcica aórtica. Bocio endotorácico.